Informe de TC de tórax
Descripción de hallazgos: Vía aérea principal permeable. No se observa focos de condensación ni nódulos sospechosos. Superficies pleurales y pericardio sin alteraciones. Corazón de tamaño normal. Grandes vasos mediastínicos de calibre y trayecto normal. No se observa adenopatías mediastínicas. Esqueleto torácico sin lesiones de aspecto agresivo.
Impresión: Sin evidencia de diseminación torácica.